Informe de TC de tórax

Descripción de hallazgos:
Se obtiene contraste adecuado de la arteria pulmonar y sus ramas. El tronco de la arteria pulmonar se observa dilatado (3.3 cm.). Numerosos defectos de llene en ramas arteriales centrales y periféricas, comprometiendo todos los lóbulos pulmonares. Ventrículo derecho aumentado de tamaño (relación ventrículo derecho-ventrículo izquierdo de 1.6). Atelectasia cicatricial del lóbulo superior derecho con abundantes bronquiectasias por tracción. También se observa algunas densidades lineales de aspecto cicatricial en el vértice del lóbulo superior izquierdo. Dilatación de arterias bronquiales.

Impresión diagnóstica:
Tromboembolismo pulmonar. Signos de sobrecarga ventricular derecha.